Informe de TC de tórax
Hallazgos: Tráquea y bronquios fuentes permeables. Moderado neumotórax izquierdo. Atelectasia y condensación del lóbulo inferior izquierdo y del segmento lingular inferior, en este último, el parénquima presenta superficie irregular, sin ser posible descartar fístula broncopleural asociada. Moderada cantidad de líquido pleural izquierdo. Pulmón derecho sin alteraciones significativas. Bandas atelectásicas en el lóbulo inferior. Grandes vasos mediastínicos de trayecto y calibre conservado. Leve cantidad de líquido pericárdico. Linfonodos mediastínicos de tamaño normal. Fracturas costales bilaterales, de aspecto no reciente, ya descritas en exámenes previos. Aplastamiento de cuerpos vertebrales dorsales quinto al séptimo, sin cambios.
Impresión diagnóstica: Moderado hidroneumotórax izquierdo. Atelectasia y condensación del lóbulo inferior izquierdo y parte de la língula. Dudosa imagen de fístula broncopleural lingular inferior. Fracturas costales bilaterales y aplastamientos vertebrales dorsales sin cambios.